TC de tórax

Descripción de hallazgos:
Artefacto de movimiento respiratorio, lo que limita la adecuada evaluación del parénquima pulmonar. Vía aérea principal permeable. Focos de vidrio esmerilado periféricos y peribroncovasculares bilaterales, algunos de morfología redondeada, junto con focos de condensación, comprometiendo todos los lóbulos pulmonares, predominantemente los inferiores. No se observa derrame pleural ni neumotórax. Grandes vasos mediastínicos de calibre normal, con ateromatosis aórtica. Corazón aumentado de tamaño. No se observa derrame pericárdico. Ateromatosis coronaria. Adenopatías cervicales inferiores izquierdas de 10 mm y paratraqueal superior derecha de 11 mm. Linfonodo subcarinal de 12 mm. No se aprecian lesiones óseas de carácter agresivo. Incidentalmente se observa hígado con prominencia cisural y contorno romo, asociado a quiste simple de 14 mm en el segmento VII. Adenopatía de 8 mm en el hilio hepático. Lesión de aspecto cistoideo en el tercio superior del riñón derecho. Mielolipoma suprarrenal izquierdo de 10 mm.

Impresión:
Neumonía multifocal, con patrón altamente sugerente de COVID-19. Cardiomegalia. Ateromatosis aortocoronaria. Adenopatías cervicales inferiores izquierdas y mediastínicas. Algunos signos de daño hepático crónico. Quiste simple en el lóbulo hepático derecho. Adenopatía en el hilio hepático, inespecífica. Lesión cistoidea renal derecha, parcialmente caracterizable en este estudio sin contraste. Mielolipoma suprarrenal izquierdo.